TC DE TÓRAX
DESCRIPCIÓN DE HALLAZGOS: Árbol traqueobronquial principal permeable. Nódulo pulmonar solido de 6 mm de morfología poligonal, en cisura mayor (imagen 181), compatible con linfonodo intrapulmonar. Opacidades reticulares subpleurales en zonas posteriores de lóbulos inferiores, asociado a bronquiolectasias por tracción, respeto subpleural y zonas de distribución peribroncovascular. Pleura y pericardio sin alteraciones. Corazón de tamaño normal. Tronco de la arteria pulmonar de calibre normal (mide 26mm). Adenopatías axilares bilaterales. No observo linfonodos mediastínicos aumentados de tamaño No identifico lesiones óseas de aspecto secundario. Esófago dilatado con contenido hidroaéreo.
IMPRESIÓN: Enfermedad pulmonar difusa fibrosante con patrón sugerente de NSIP asociado a dilatación esofágica, considerar dentro de los diferenciales esclerodermia. Adenopatías axilares bilaterales.